Informe de TC de tórax
Descripción de hallazgos: Aorta torácica permeable y de calibre conservado. No se observa dilataciones focales ni flap de disección. Troncos supraaórticos permeables y de calibre normal. Tronco de la arteria pulmonar de calibre normal. Hipertrofia de las paredes de los ventrículos y aurícula izquierda. Leve cantidad de líquido pericárdico. Linfonodos mediastínicos de tamaño normal. Vía aérea principal permeable. Opacidades pulmonares en vidrio esmerilado de distribución peribroncovascular, de predominio central, en el hemicampo pulmonar izquierdo asociado a pequeños focos de relleno alveolar. Respecto a examen previo, actualmente no se identifica opacidades en vidrio esmerilado en el pulmón derecho. Focos de enfisema centrolobulillar bilateral. Atelectasia parcial de los lóbulos inferiores. Leve derrame pleural bilateral mayor a derecha. No se observa dilatación de las arterias bronquiales. Persiste cuerpo extraño metálico en el espesor del músculo pectoral menor izquierdo.
Impresión: Opacidades pulmonares izquierdas en vidrio esmerilado según lo descrito, que pudieran corresponder a focos de hemorragia alveolar dado los antecedentes clínicos. Atelectasia parcial de los lóbulos inferiores. Leve derrame pleural bilateral mayor a derecha. Hipertrofia biventricular y auricular izquierda. Cuerpo extraño en pared torácica anterior izquierda.